INFORME DE TC DE TÓRAX
DESCRIPCIÓN DE HALLAZGOS: Examen limitado por marcado artefacto de movimiento respiratorio y estudio en expiración. Vía aérea central permeable. Condensación y atelectasia parcial del lóbulo inferior derecho y língula y de todo el lóbulo inferior izquierdo. Opacidades nodulares de relleno alveolar en lóbulos superiores. Leve derrame pleural bilateral, algo mayor a izquierda. No se observa neumotórax. Grandes vasos mediastínicos de calibre conservado, con placas de ateroma parietales aórticas y en troncos supraaórticos. Corazón levemente aumentado de tamaño. Calcificaciones en plano valvular aórtico y arterias coronarias. No se observa derrame pericárdico. Linfonodos mediastínicos de tamaño normal. No se observa colecciones mediastínicas delimitadas. Signos de esofagostomía superior izquierda. Tubos endoluminales en esófago medio y distal con extremos infradiafragmáticos. Catéter venoso yugular derecho con extremo insinuado en vena cava superior.
IMPRESIÓN: Condensación y atelectasia de língula y lóbulos inferiores. Opacidades de relleno alveolar en lobulos superiores. Leve derrame pleural bilateral. Ateromatosis calcica aórtica, de arterias coronarias y troncos supraaórticos. Cardiomegalia leve.